Hallazgos: Vía aérea principal permeable. Leve dilatación cilíndrica bronquiolar bibasal. Leve enfisema pulmonar paraseptal. Persiste tenue retículo y vidrio esmerilado subpleural bibasal, estable. No se observa panalización. No se observa condensaciones ni nódulos de carácter sospechoso. Aumento difuso leve tamaño de la glándula tiroides. Grandes vasos mediastínicos de calibre normal. Calcificaciones parietales aórticas y en troncos supraaórticos. Corazón aumentado de tamaño en forma global. Extensas calcificaciones en arterias coronarias. Leve derrame pericárdico. Clips quirúrgicos en el mediastino anterior, no es visible el nódulo descrito en examen previo. No se observaron adenopatías ni derrame pleural. No se observa lesiones óseas de carácter destructivo. Cambios degenerativos en columna vertebral. Marcapasos pectoral anterior izquierdo, con extremos de electrodos en aurícula derecha, el tercio apical del VD y en el seno coronario a la altura del septo interventricular. Cálculo calcificado en el lumen vesicular.
Impresión diagnóstica: Enfermedad pulmonar intersticial con patrón indeterminado, estable. Enfisema pulmonar. Leve derrame pericárdico. Cardiomegalia. Colelitiasis.